Tomografía computada de tórax
Hallazgos: Examen con buena opacificación de la arteria pulmonar y sus ramas. Presenta artefacto de movimiento respiratorio. No se observan defectos de llene en el árbol arterial pulmonar compatibles con trombos. Tronco de la arteria pulmonar de 46 mm de diámetro. La raíz aórtica mide 43 mm. Severa cardiomegalia a expensas del crecimiento de las aurículas, predominantemente la izquierda. Cámaras cardiacas de tamaño conservado, con relación VD/VI < 1. Válvula mitral protésica. Ateromatosis cálcica del cayado aórtico y marginal de la aorta descendente. No se observan linfonodos mediastínicos aumentados de tamaño. No se observa derrame pleural ni pericárdico. Árbol traqueo-bronquial principal permeable. Pulmones poco insuflados, sin imágenes de condensación ni nódulos. Se observan algunas atelectasias subsegmentarias bilaterales basales No se observan lesiones óseas traumáticas ni destructivas. Incipiente espondilosis dorsal multisegmentaria. Alambres de esternotomía contínuos. Marcapaso subclavicular izquierdo con extremo distal de electrodo en ventrículo derecho. En pared abdominal se identifica aumento de volumen del de recto abdominal izquierdo de 51 x 27 mm medidos en corte axial, compatibles con hematoma.
Impresión diagnóstica: Examen negativo para tromboembolismo pulmonar. Severa cardiomegalia a expensas de ambas aurículas. Algunos signos de hipertensión pulmonar. Aumento de volumen en el músculo recto abdominal izquierdo, sobre el cual se encuentra pequeño foco hemorrágico en el tejido celular subcutáneo de la pared abdominal. Ateromatosis calcificada del cayado aórtico y de la aorta descendente.